Descripción de hallazgos:
Examen técnicamente adecuado, con correcta opacificación de arteria pulmonar y sus ramas. No se observan defectos de llenado del árbol arterial pulmonar. El tronco de la arteria pulmonar mide 27 mm. Corazón de tamaño normal, con una relación VD / VI menor a 1. No se observa engrosamiento ni derrame pericárdico. Grandes vasos mediastínicos de trayecto y calibre conservados. En mediastino anterior se observa una masa de contornos lobulados con densidad de partes blandas que mide aproximadamente 10 cm diámetro mayor. Tiroides aumentada de tamaño. No se observan adenopatías hiliares ni mediastínicas. Árbol traqueo-bronquial principal permeable. No se observa focos de condensación ni nódulos de aspecto sospechoso. No se observa engrosamiento ni derrame pleural. Tampoco hay signos de neumotórax. Esqueleto torácico sin evidencia lesión ósea traumática ni destructiva.

Impresión:
Examen sin evidencia tromboembolismo pulmonar. Masa mediastínica anterior, que impresiona corresponder a timo siendo menos probable adenopatías.